Hallazgos: Tráquea y bronquios principales permeables. Distorsión de la arquitectura pulmonar, determinada por una banda parenquimatosa parcialmente calcificada en el lóbulo superior derecho que tracciona la pleura adyacente, con extensión al segmento superior del lóbulo inferior derecho, y otra lesión retráctil con bronquiectasias por tracción en el segmento lateral del lóbulo medio. Además existe un compromiso difuso de patrón reticular fino, de predominio periférico y basal, sin panalización. Múltiples nódulos pulmonares calcificados bilaterales, que no han variado en forma significativa respecto a control previo, y estructuras mediastínicas sin alteraciones significativas. No observo adenopatías en el mediastino ni en los hilios pulmonares. Al comparar con imágenes de estudio previo disponible las lesiones pulmonares calcificadas y retráctiles no han variado en forma significativa, sin embargo el compromiso difuso de predominio periférico y basal descrito ha progresado en forma significativa.
Impresión: Hallazgos sugerentes de una enfermedad pulmonar difusa con elementos de fibrosis, de patrón no consistente con UIP, y con progresión respecto a tomografía de año 2010. Múltiples granulomas calcificados y áreas de retracción del parénquima pulmonar compatibles con enfermedad granulomatosa antigua secuelada.